Informe de TC de tórax
Hallazgos: Examen técnicamente adecuado, con buena opacificación de la arteria pulmonar y sus ramas. No se observan defectos de llene en el árbol arterial pulmonar compatibles con trombos. Tronco de la arteria pulmonar de 30 mm de diámetro. Cámaras cardiacas de tamaño conservado, con relación VD/VI < 1. Extensas calcificaciones en vasos coronarios. Restantes grandes vasos mediastínicos de calibre conservado. Leve cantidad de placas ateromatosas cálcicas aórticas y en origen de los vasos supraaórticos. No se observan linfonodos mediastínicos mayores de 10 mm. Superficies pleurales y pericardio sin alteraciones. Árbol traqueo-bronquial principal permeable. Pulmones sin imágenes de condensación ni nódulos mayores de 5 mm. Banda atelectásica en lóbulo superior derecho. Esqueleto torácico sin lesiones infiltrativas evidentes. Cambios degenerativos en columna dorsal.
Impresión diagnóstica: Examen sin evidencias de tromboembolismo pulmonar. Enfermedad edematosa de vasos coronarios. Leve ateromatosis aórtica y de vasos supraaórticos. Bocio con la presencia de un nódulo de 8 mm.